Informe de TC de tórax

Descripción de hallazgos:
Examen técnicamente adecuado, con buena opacificación de la arteria pulmonar y sus ramas. No se observan defectos de llene en el árbol arterial pulmonar compatibles con trombos. Tronco de la arteria pulmonar de 25 mm de diámetro. Cámaras cardiacas de tamaño conservado, con relación VD/VI < 1. Ateromatosis calcificada coronaria. No se observa derrame pericárdico significativo. Grandes vasos mediastínicos de calibre normal. Aorta y arteria subclavia izquierda con placas ateromatosas parcialmente calcificadas. Catéter venoso central yugular derecho, con extremo distal en vena cava superior. No se observan linfonodos mediastínicos aumentados de tamaño. Se ha instalado un tubo pleural basal derecho. Persiste ascenso del hemidiafragma derecho, sin variaciones significativas, con disminución del derrame pleural del mismo lado, actualmente de leve cuantía, y regresión parcial de las atelectasias del lóbulo medio e inferior ipsilateral. Ha aparecido neumotórax apical derecho de leve cuantía. Leve aumento del derrame pleural izquierdo, actualmente moderado, asociado a atelectasia de los segmentos basales del lóbulo inferior izquierdo, sin variaciones significativas. Vía aérea principal permeable. Engrosamiento bronquial difuso bilateral, de predominio en los segmentos basales del lóbulo inferior derecho, asociado a imágenes de impactación mucosa. Condensación - atelectasia subsegmentaria basal posterior derecha y opacidades centrolobulillares en árbol en brote de predominio en los segmentos basales ipsilaterales. No se identifican nódulos pulmonares sospechosos. Esqueleto torácico sin lesiones infiltrativas ni destructivas evidentes. Cambios degenerativos multisegmentarios en columna torácica.

Impresión diagnóstica:
Sin evidencia de tromboembolismo pulmonar. Disminución del derrame pleural derecho, actualmente de leve cuantía, con regresión parcial de las atelectasias de los lóbulos medio e inferior del mismo lado, y leve aumento del derrame pleural izquierdo, actualmente moderado, asociado a atelectasia de los segmentos basales del lóbulo inferior izquierdo. Neumotórax apical derecho de leve cuantía, no visible en estudio previo. Condensación - atelectasia subsegmentaria basal posterior derecha y opacidades centrolobulillares en árbol en brote, posiblemente en contexto inflamatorio-infeccioso. Resto del estudio sin variaciones significativas.